TC DE TÓRAX
HALLAZGOS: Árbol tráqueo-bronquial principal permeable. Neumotórax leve izquierdo menor de 10%. No se observan bulas parenquimatosas Grandes vasos mediastínicos de trayecto y calibre normal. No se observa derrame pleural. No se observa linfonodos mediastínicos aumentados de tamaño. Corazón de tamaño normal.
IMPRESIÓN DIAGNÓSTICA: Neumotórax izquierdo de aproximadamente un 15%. No se observan bulas o quistes subpleurales.